Tomografía computada de tórax

Hallazgos:
Adquisición en espiración y con artefacto de movimiento respiratorio, lo que limita la interpretación del examen. Árbol traqueo-bronquial principal permeable, de paredes engrosadas y con calcificaciones bronquiales. Disminución de volumen y atelectasias subsegmentarias bibasales. No se observa imágenes de condensación ni nódulos sospechosos. Superficies pleurales y pericardio sin alteraciones. No se observa derrame pleural. Leve derrame pericárdico con bolsillos de hasta 9 mm. Corazón de tamaño normal. Gruesas calcificaciones en el anillo de la válvula mitral. Calcificaciones coronarias. Aorta elongada, de diámetro normal. Calcificaciones aorticas y de vasos supra-aórticos. El tronco de la arteria pulmonar mide 30 mm. No se observa adenopatías mediastínicas ni hilares. Linfonodos retrocurales de hasta 6 mm. Acuñamiento anterior del cuerpo vertebral T12. Tiroides difusamente aumentada de tamaño, con nódulos bilaterales. Incidentalmente se aprecian pequeñas lesiones hepáticas hipodensas. Nódulo suprarrenal izquierdo. Pequeño cálculo renal izquierdo.

Impresión diagnóstica:
Atelectasias subsegmentarias bibasales. Ateromatosis aortica, de vasos supra-aórticos y calcificaciones coronarias. Fractura por compresión de T12. Bocio multinodular. Puede caracterizarse mejor con ultrasonido. Nódulo suprarrenal izquierdo. Lesiones focales hepáticas, posiblemente quistes.